Hallazgos: Árbol traqueo-bronquial principal permeable. Engrosamiento difuso de las paredes bronquiales, mayor hacia los lóbulos inferiores. Pequeños focos de condensación periféricos en los lóbulos inferiores, mayor a derecha. Opacidades en vidrio esmerilado periféricas en los lóbulos superiores, mayor a izquierda. Engrosamiento liso de los septos interlobulillares y del intersticio axial, de predominio hacia los lóbulos inferiores. No se observa derrame pleural ni pericárdico. Corazón de tamaño normal. Grandes vasos mediastínicos de trayecto y calibre conservados. Adenopatías mediastínicas paratraqueales superiores e inferiores bilaterales, subaórticos, paraaórticos, subcarinales, paracardíacas derechos e hiliares bilaterales de hasta 13 mm. Adenopatías axilares y retropectorales bilaterales hasta 18 mm. Esqueleto torácico sin lesiones traumáticas ni infiltrativas.
Impresión: Focos de condensación y en vidrio esmerilado bilaterales, que pueden corresponder a cuadro inflamatorio-infeccioso. Adenopatías mediastínicas, hiliares y axilares bilaterales. Patrón intersticial pulmonar bilateral que puede corresponder a congestión o ser inflamatorio.